Tomografía computada de tórax
Hallazgos: Persisten las lesiones pulmonares, la mayoría de ellas con franca cavitación de paredes finas. No se han agregado otras lesiones o focos de condensación pulmonar. Se ha agregado leve derrame pleural derecho. Mínimo neumotórax derecho. Grandes vasos de configuración y calibre conservado. No se observa derrame pericárdico. Linfonodos mediastínicos de tamaño normal. Disminución del enfisema subcutaneo.
Impresión: Control de aspergilosis pulmonar.